Descripción de hallazgos:
Tráquea y bronquios principales de calibre conservado y permeables. Aorta y vasos supraaórticos de calibre conservado. Mínima calcificación de el arco aortico hacia caudal, no hay calcificaciones de la aorta ascendente, ni descendente torácica. Pulmones normalmente insuflados, de adecuada transparencia. Pequeño nódulo de 5 mm en segmento lateral del lóbulo medio. No se observa foco de condensación. No se observa derrame pleural ni neumotórax. Corazón de tamaño normal, sin evidencias de derrame pericárdico. No se observan adenopatías mediastínicas. Plano adiposo retroesternal conservado, no se ve estructuras vasculares en esta area.

Impresión diagnóstica:
Pequeño nódulo en lóbulo medio, de naturaleza indeterminada.